TC de tórax

Antecedentes clínicos:
Obs EPOC.

Hallazgos:
Tráquea y bronquios permeables. Leve engrosamiento paredes bronquiales, secreciones endobronquiales y algunas tapones mucosos. Bandas atelectásicas subsegmentarias en las regiones anteriores de los lóbulos superiores y pequeña condensación medial anterior izquierda. Enfisema pulmonar de predominio paraseptal leve. No se observan focos de condensación. Nódulos subsólido de 6 mm en el lóbulo inferior derecho (imagen 153) Opacidades irregulares periféricas superiores de aspecto residual. Superficies pleurales normales. Aorta torácica y arteria pulmonar de calibre conservado. Placas de calcio en la pared aórtica y de las arterias coronarias. Linfonodos hiliares y mediastínicos de tamaño normal. Estructura ósea sin lesiones destructivas o infiltrativas.

Impresión:
Signos inflamatorios bronquiales. Leve enfisema pulmonar. Pequeño nódulos sólido derecho inespecífico. Aterosclerosis aórtica y coronaria.